TC DE TÓRAX
HALLAZGOS: Árbol traqueal y bronquial principal derecho permeable, con secreciones traqueales. Aumento de tamaño de la masa pulmonar izquierda central, que se extiende a mediastino medio y anterior, engloba la rama izquierda de la arteria pulmonar, infiltra la vena pulmonar superior izquierda, el bronquio del LSI, bronquios lingular y del segmento superior del LII. Ha reaparecido una extensa atelectasia del lóbulo superior izquierdo y de parte del lóbulo inferior, con áreas hipodensas mal delimitadas en su espesor. No hay representación de ramas arterias pulmonares izquierdas, salvo de la rama del segmento anterior del lóbulo superior. La masa previamente descrita contacta el pericardio izquierdo, sin un claro plano de clivaje. Aumento de densidad del tejido adiposo mediastínico anterior izquierdo, inespecífico. Han aparecido cavitaciones de hasta 34 mm en el LII, en las zonas de opacidades nodulares previamente descritas, las que además han aumentado de tamaño, con disminución de las opacidades en vidrio esmerilado circundantes. Nódulo pulmonar en LSD de 5 mm, sin cambios. Extenso enfisema pulmonar centrolobulillar y paraseptal bilateral, con bulas. Derrame pleural izquierdo leve sin cambios. Linfonodos supraclaviculares y mediastínicos prevasculares, paratraqueales superiores e inferiores y retrocrurales bilaterales de hasta 7 mm, de mayor tamaño que en estudio previo. Corazón de tamaño normal. Leve derrame pericárdico.
IMPRESIÓN: Control de neoplasia pulmonar izquierda, con aumento de tamaño de la masa principal y del componente atelectásico distal. Derrame pleural izquierdo y derrame pericárdico leves. Nódulos cavitados en LII, de mayor tamaño que en examen previo. Linfonodos mediastínicos y supraclaviculares de leve mayor tamaño. Enfisema pulmonar severo.